Antecedente: Enfermedad mixta del tejido conectivo. Elevado. Traquea y bronquios permeables, de calibre normal. Parénquima pulmonar de estructura conservada, sin focos de condensación ni nódulos sospechosos. No se observan signos de enfermedad pulmonar intersticial. Superficies pleurales normales, sin derrame. Grandes vasos mediastino de trayecto y calibre conservado. El tronco de la arteria pulmonar es de calibre normal, mide 25 mm. Corazón de tamaño normal. Leve cantidad de líquido pericárdico. No se observan adenopatías hiliares o mediastínicas. Glándula tiroides de estructura heterogénea. No se observan lesiones óseas.
Impresión diagnóstica: Examen sin hallazgos significativos.